Hallazgos:
Arbol traqueobronquial principal permeable. No se evidencian focos de condensación pulmonar. Se observan pequeños nódulos, 2 en el segmento superior del lóbulo inferior izquierdo, en vidrio esmerilado de 4 y 3,5 mm, uno de 2 mm en el segmento anterior del lóbulo superior derecho y otro de 2 mm en el segmento basal lateral del lóbulo inferior derecho. No se observa derrame pleural ni neumotórax. Grandes vasos mediastínicos de calibre y trayecto conservado. No se evidencian adenopatías mediastínicas ni hiliares. Cámaras cardiacas de adecuada amplitud.

Impresión diagnóstica:
Pequeños nódulos pulmonares de aspecto indeterminado. Se sugiere control en 3 meses.